TC DE TÓRAX

DESCRIPCIÓN DE HALLAZGOS:
Árbol tráqueo bronquial principal permeable. Engrosamiento bronquial difuso. En segmento basal posterior del lóbulo inferior derecho se observa un nódulo pulmonar cavitado de 15 mm de diámetro y de bordes irregulares. Asocia la presencia de otros nódulos adyacentes y subpleurales cercanos de hasta 8 mm (imagen 282). Nódulos pulmonares sólidos bilaterales de entre 5 y 9 mm, a modo de ejemplo el de mayor tamaño de 9 mm en segmento basal lateral izquierdo (imagen 242). Otros nódulos sólidos de 5 mm en cisura menor (imagen 153), en segmento basal lateral derecho (imagen 240) y de 5 y 6 mm en el segmento basal posterior izquierdo (imágenes 282 y 278). Leve enfisema pulmonar centroacinar y paraseptal de predominio en lóbulos superiores. Algunas opacidades nodulares centrolobulillares en lóbulos superiores, más evidentes en segmento anterior del lóbulo superior izquierdo. Pericardio sin alteraciones. No se observa derrame pleural. Corazón de tamaño normal. Grandes vasos mediastínicos de trayecto y calibre normales. Tronco de la arteria pulmonar de 22 mm de diámetro. Adenopatías hiliares bilaterales de hasta de 11 mm. Esqueleto torácico sin lesiones destructivas ni infiltrativas evidentes.

IMPRESIÓN DIAGNÓSTICA:
Nódulo pulmonar cavitado en lóbulo inferior derecho de aspecto neoplásico y que impresiona corresponder a lesión primaria. Asocia la presencia de nódulos pulmonares bilaterales, que pueden corresponder a implantes secundarios Adenopatías hiliares bilaterales. Leve enfisema pulmonar y opacidades nodulares centrolobulillares que pueden traducir bronquiolitis respiratoria.